Descripción de hallazgos: Tráquea y bronquios principales permeables, con leve engrosamiento difuso de las paredes bronquiales. Extenso enfisema centrolobulillar y para-septal en ambos campos pulmonares, de predominio en lóbulos superiores las de mayor extensión con respecto a estudio previo. Pequeño foco periférico de condensación basal medial en lóbulo inferior derecho. Atelectasias subsegmentarias en ambos lóbulos inferiores. Nódulo subpleural de 5 mm en el segmento basal posterior del lóbulo inferior derecho (imagen 226), sin cambios. Se observan además otros nódulos pulmonares, sin cambios (89, 94). Pequeñas imágenes de impactación mucosa bronquial. Corazón de tamaño normal. Aneurisma fusiforme de la aorta torácica descendente, distal, que alcanza diámetro máximo de 39 mm. Grandes vasos mediastínicos de calibre normal. Arteria subclavia derecha aberrante. Ateromatosis del arco aórtico y en sus porciones ascendente y descendente. No se observa derrame pleural. No se observan linfonodos mediastínicos mayores de 10 mm. Esqueleto torácico sin lesiones destructivas evidentes.
Impresión: Enfisema pulmonar severo, con progresión respecto a tomografía previa. Nódulos pulmonares sin cambios desde el año 2010, que corresponde a comportamiento de nódulos benignos. Pequeño foco de consolidación del lóbulo inferior derecho aspecto inflamatorio infeccioso. Aneurisma fusiforme de la aorta torácica descendente distal. Ateromatosis aórtica.